Tomografía computada de tórax
Hallazgos: Árbol tráqueo-bronquial principal permeable. Nódulo de 5 mm en el lumen del bronquio segmentario basal lateral del lóbulo inferior derecho. Numerosos nódulos pulmonares bilaterales distribuidos al azar, de distintos tamaños. Los mayores alcanzan hasta 9 mm Grandes vasos mediastínicos de trayecto y calibre normal. Derrame pleural laminar bilateral. Adenopatías paracardiacas derechas, la mayor de 8 mm Corazón de tamaño normal. Nódulos subcutáneos en pared torácica y lumbar, el mayor de aproximadamente 9 mm
Impresión diagnóstica: Los nódulos pulmonares, subcutáneos, endobronquial y adenopatías mediastínicas son compatibles con metástasis.